TOMOGRAFÍA COMPUTADA DE TÓRAX

HALLAZGOS:
Árbol tráqueo-bronquial principal permeable. Tubo traqueal a 14 mm de la carina. Grandes vasos mediastínicos de trayecto y calibre normal. Múltiples áreas de condensación comprometiendo lóbulos superior, medio e inferior derecho y superior e inferior izquierdos. Presentan mayor extensión en el campo pulmonar izquierdo. Se asocian a áreas parcheadas con densidad en vidrio esmerilado Derrame pleural izquierdo laminar. No se observa linfonodos mediastínicos aumentados de tamaño. Corazón de tamaño normal. Sonda enteral avanzada hasta abdomen.

IMPRESIÓN:
Hallazgos compatibles con neumonia multifocal. Tubo traqueal en situación baja.